Tomografía computada de tórax
Hallazgos: Tráquea y bronquios principales permeables. Se ha instalado una cánula de traqueostomía a 40 mm de la carina, bien situada, con secreciones adyacentes en su segmento más proximal. Focos de condensación y escasas opacidades en vidrio esmerilado con compromiso de todos los lóbulos pulmonares, en una distribución predominantemente periférica, que no ha variado significativamente en su extensión y densidad respecto a estudio previo. Estos hallazgos se asocian a bronquiectasias que predominan en el lóbulo superior izquierdo y lóbulo inferior derecho. No se aprecian nuevas opacidades pulmonares. Ha disminuido el derrame pleural bilateral leve, de densidad líquida y sin signos de loculación. Grandes vasos mediastínicos de trayecto y calibre habituales. Ateromatosis calcificada aórtica y subclavia izquierda sin cambios. Catéter venoso central yugular derecho con extremo distal en aurícula derecha. Catéter epicutáneo subclavio izquierdo con extremo distal en vena cava superior. Corazón de tamaño normal, sin derrame pericárdico. Calcificaciones coronarias. Adenopatías mediastínicas e hiliares de similar tamaño. Esqueleto torácico sin lesiones de aspecto agresivo. Cambios degenerativos dorsales. Sonda enteral con extremo distal en el cuerpo gástrico. En las porciones visibles del abdomen se identifica colecistolitiasis y un quiste renal derecho, conocidos, sin cambios.
Impresión: Neumonía multifocal bilateral con elementos de organización, sin cambios significativos de la opacidades pulmonares. Derrame pleural bilateral de leve menor cuantía. Adenopatías mediastínicas e hiliar derecha, sin cambios. Resto sin variaciones significativas.